Descripción de hallazgos: Árbol traqueo-bronquial principal permeable. Bandas atelectasicas subsegmentarias bibasales. No se observan imágenes de condensación. No se observa nódulo en el segmento posterior del LSD descrito en examen previo ni otros nódulos mayores de 4mm. Superficies pleurales y pericardio sin alteraciones. Corazón de tamaño normal. Grandes vasos mediastínicos de trayecto y calibre normales. Pequeñas placas ateromatosas calcificadas en arco aórtico. No se observan linfonodos mediastínicos aumentados de tamaño. En el esqueleto visible se observan múltiples lesiones liticas de distintos tamaños, las más definidas a nivel de los cuerpos vertebrales desde D6 a L1.
Impresión diagnóstica: Extenso compromiso esquelético caracterizado por lesiones líticas difusas, compatibles con compromiso secundario a mieloma. Atelectasias basales.